Informe de TC de tórax

Hallazgos:
Árbol traqueo-bronquial principal permeable. Pulmones adecuadamente insuflados, sin imágenes de condensación ni nódulos. Superficies pleurales sin alteraciones. Se observa escaso gas en pared anterior cardiaca posiblemente artefactual o por instrumentalizacion de vaso periferico.. Corazón de tamaño normal. Grandes vasos mediastínicos de trayecto y calibre normales. No se observan linfonodos mediastínicos aumentados de tamaño. Esqueleto torácico sin lesiones traumáticas ni infiltrativas evidentes. Pequeñas burbujas de gas en articulaciones esternoclaviculares.

Impresión diagnóstica:
Estudio sin hallazgos significaivos.